Informe de TC de tórax

Hallazgos:
Los dos nódulos del LSD, uno de ellos subpleural, no presentan cambios. No se han agregado nuevos nódulos pulmonares. Árbol tráqueo-bronquial principal permeable. Grandes vasos mediastínicos de trayecto y calibre normal. No se observa derrame pleural. No se observa linfonodos mediastínicos aumentados de tamaño. Corazón de tamaño normal.

Impresión:
Pequeños nódulos pulmonares de naturaleza indeterminada, estables en tamaño.